Informe de TC de tórax

Hallazgos:
Vía aérea principal permeable, con secreciones en el lumen de la tráquea. Tubo traqueal con extremo distal a 58 mm de la carina. Derrame pleural bilateral moderado, no loculado. Atelectasia parcial de los lóbulos inferiores, mayor a izquierda. Engrosamiento del intersticio axial y septal liso bilateral, con algunas opacidades en vidrio esmerilado peribroncovasculares. No se observa neumotórax. Grandes vasos mediastínicos de calibre conservado. Placas de ateroma calcificadas parietales aórticas. Corazón de tamaño conservado. Extensas calcificaciones en arterias coronarias, especialmente en el territorio izquierdo. Catéteres centrales derechos con extremos en vena cava superior. Sonda enteral avanzada a abdomen. Sin lesiones óseas de carácter agresivo.

Impresión:
Derrame pleural bilateral moderado. Signos de edema pulmonar. Ateromatosis aortocoronaria.